TC de tórax

Hallazgos:
Marcapasos tricameral en región pectoral izquierda, con electrodos conectados y cables continuos, cuyos extremos distales se encuentran posicionados en vena cava inferior, aurícula derecha y ventrículo derecho. El extremo distal del electrodo ventricular derecho se orienta hacia el ápex, donde se identifica perforación de la pared e impronta del pericardio. Asocia la presencia de leve derrame pericárdico de densidad liquida, con un espesor máximo de 12 mm. No se identifican cambios inflamatorios del tejido adiposo epipericárdico. No se observa derrame pleural significativo. Árbol traqueo-bronquial principal permeable. No se identifican imágenes de condensación. Pequeños nódulos pulmonares sólidos de 5 y 4 mm en lóbulo inferior izquierdo (imágenes 235 y 239 respectivamente) y en lóbulo medio de 5 y 4 mm (imagen 187 y 209 respectivamente). Grandes vasos mediastínicos de calibre y trayecto conservados. Escasas placas calcificadas en arco aórtico. No se observan adenopatías mediastínicas ni axilares. Discreto enfisema y aumento de densidad en las partes blandas de la pared torácica superior izquierda, adyacente al sitio de colocación del dispositivo de marcapasos. Esqueleto torácico sin lesiones de aspecto infiltrativo ni destructivas evidentes. Pequeña hernia hiatal por deslizamiento Algunos divertículos colónicos, sin signos de complicación.

Impresión:
Control de instalación marcapasos, con signos de perforación de la pared del ápex del VD. Leve derrame pericárdico asociado. Pequeños nódulos pulmonares, inespecíficos. Leve ateromatosis aórtica. Hernia hiatal.